Hallazgos:
Opacidades reticulares intralobulillares en vidrio esmerilado asociado en algunas zonas a bronquiectasias por tracción. No se observa panal. No se observa nódulos centro lobulillares ni áreas de atenuacion en mosaico. El árbol traqueo bronquial principal se observa permeable. La arteria pulmonar se observa dilatada. Calcificaciones en arterias coronarias. Cámaras cardiacas de tamaño en límite normal superior. Calcificaciones en el plano de la válvula aórtica. En mediastino medio se observa numerosos linfonodos, menores de 10 mm. de diámetro en el eje menor. Hernia hiatal.

Impresión:
Enfermedad pulmonar difusa con elementos de fibrosis. Su aspecto es compatible con NSIP fibrosa.